DESCRIPCIÓN DE HALLAZGOS: Disminución de tamaño de la masa pulmonar derecha, que mide 26 x 40 mm, compromete lóbulos medio y superior, y que determina amputación de los bronquios segmentarios para lóbulo medio y en menor medida de las arterias segmentarias correspondientes y de la vena pulmonar superior derecha. Persiste atelectasia del lóbulo medio. No se han agregado áreas de condensación ni derrame pleural. Moderado enfisema pulmonar centrolobulillar, sin cambios. Corazón de tamaño normal. Grandes vasos mediastínicos de calibre y trayecto conservados. Vena yugular interna izquierda pequeña, posiblemente en contexto de trombosis antigua. Disminución de tamaño de la adenopatía hiliar derecha, que actualmente mide 11 mm (previamente 14 mm). Adenopatía subaórtica de 10 mm. Resto de linfonodos mediastínicos sin cambios significativos. No se han agregado lesiones óseas destructivas.
IMPRESIÓN DIAGNÓSTICA: Disminución de tamaño de la masa pulmonar y adenopatía hiliar derechas. Resto sin cambios significativos.